HALLAZGOS: Vía aérea principal permeable. Pulmones con focos de vidrio esmerilado bilateral, de predominio peribroncovascular en lóbulos inferiores, mayor a derecha, algunos con distribución perilobulillar. Atelectasia subsegmentaria anterior en el LSD, con leve dilatación bronquiolar. No se observa nódulos pulmonares mayores de 5 mm, derrame pleural ni neumotórax. Pleuras y pericardio sin alteraciones evidentes. Corazón de tamaño normal. Grandes vasos mediastínicos de calibre y trayecto conservado. Linfonodos retrocrurales derechos aumentados de tamaño hasta 11 mm. Esqueleto torácico sin lesiones traumáticas ni infiltrativas.
IMPRESIÓN DIAGNÓSTICA: Focos de vidrio esmerilado bibasales, inespecíficos, considerar toxicidad por drogas y menos probablemente infección. Adenopatías retrocrurales derechas.